TC de tórax

Antecedentes clínicos:
CA de colon etapa IV. Quimioterapia. Se cuenta con tomografía del 6 de octubre para comparar.

Descripción de hallazgos:
Tráquea y bronquios permeables. No se observan focos de condensación ni nódulos. No se observa derrame pleural. Corazón y grandes vasos sin variaciones. No se observan adenopatías hiliares o mediastínicas. Las lesiones óseas costales han aumentado de tamaño p.ej. la de mayor tamaño del quinto arco costal derecho que medía 70 mm de diámetro anteroposterior, actualmente mide 84 mm en el mismo eje y al mismo nivel. Han aumentado levemente de tamaño las otras lesiones costales visibles. Se hecho evidente un aplastamiento del cuerpo vertebral de T10. Persiste la lesión de la región escapular izquierda, con calcificaciones en su espesor.

Impresión diagnóstica:
Aumento del compromiso óseo metastásico al comparar con estudio anterior.